Tomografía computada de tórax
Descripción de hallazgos: Tráquea y vía aérea central permeables. Parénquima pulmonar bien expandido, sin nódulos sospechosos. Nódulo calcificado en el lóbulo superior izquierdo sin cambios. No hay adenopatías mediastínicas, hiliares ni supraclaviculares. Aorta y arteria pulmonar de calibre normal. Corazón de tamaño conservado. No hay alteraciones pericárdicas. No observo lesiones óseas de carácter sospechoso.
Impresión diagnóstica: Sin evidencias de diseminación torácica de primario conocido.